Tomografía computada de tórax

Descripción de hallazgos:
Extenso enfisema centrolobulillar y panlobulillar bilateral y difuso, mas acentuado en lóbulo superiores, asociado a bulas apicales, la mayor a derecha que mide hasta 6 cm. Engrosamiento septal y opacidad reticular escasa cortical en lóbulos inferiores, asociadas a bronquiectasias por tracción.. Nódulo sólido en el segmento posterior del lóbulo superior derecho, que mide 8 mm. En el segmento basal lateral derecho, se identifican dos nódulos sólidos que miden 7 mm. Nódulo sólido en el segmento basal posterior y basal lateral izquierdo, que miden 6 mm. Atelectasia del segmento medial del lóbulo medio y segmento anterior del lóbulo superior izquierdo. Corazon aumentado de tamaño. Leve derrame pericardico. Severa dilatación del tronco de la arteria pulmonar y ramas principales, el tronco mide 46 mm. Placas de ateroma calcificadas en aorta, ramas supraaórticas y arterias coronarias. Se observa aumento de tamaño de linfonodos paratraqueales inferiores y subaórticos, que miden hasta 10 mm. No se aprecian lesiones óseas destructivas.

Impresión:
Severo enfisema pulmonar de predominio en LS asociado a leve fibrosis cortical basal. Multiples nódulos pulmonares de aspecto indeterminado. Signos de hipertension pulmonar. Cardiomegalia. Leve derrame pericardico. Ateroesclerosis aórtica, ramas supraaórticas y arterias coronarias. Adenopatias mediastínicas.